Hallazgos: Tráquea y bronquio principal permeable. Engrosamiento difuso de las paredes bronquiales e impactaciones mucosas en los lóbulos inferiores. Han aumentado significativamente los nódulos centrolobulillares de los lóbulos inferiores, especialmente a derecha, la mayoría con morfología en "árbol en brote". Pequeñas opacidades de relleno alveolar periféricas en el lóbulo inferior derecho. Densidades micronodulares periféricas en el lóbulo superior izquierdo, sin cambios. Opacidad nodulares centrolobulillares en vidrio esmerilado peribroncovasculares en el segmento superior del lóbulo inferior izquierdo. Leve enfisema pulmonar paraseptal. No se observa derrame pleural ni pericárdico. Aumento de calibre del tronco arterial pulmonar, mide 30 mm. Calcificaciones parietales aórticas. Catéter yugular derecho con extremo en vena cava superior. Corazón de tamaño normal. Calcificaciones en el plano valvular aórtico y arterias coronarias. Linfonodos mediastínicos paratraqueales inferiores derechos y subcarinales aumentados de tamaño hasta 12 mm. Pequeña hernia hiatal por deslizamiento. Sin lesiones óseas de carácter agresivo. Algunos divertículos en las porciones valorables del colon, sin signos de complicación.
Impresión: Signos de bronquiolitis infecciosa bilateral. Adenopatías mediastínicas. Dilatación de la arteria pulmonar. Hernia hiatal. Ateromatosis aortocoronaria. Leve enfisema pulmonar.